INFORME DE TC DE TÓRAX
HALLAZGOS: Árbol traqueo-bronquial principal permeable, con tubo endotraqueal a 34 mm de la carina. Algunas secreciones en el lumen del bronquio lobar inferior derecho. Han regresado casi totalmente los focos de condensación del lóbulo superior derecho y del lóbulo medio, actualmente corresponden a extenso vidrio esmerilado asociado a leve engrosamiento septal liso. Persiste los focos de condensación en el lóbulo inferior derecho, aunque de menor tamaño. Persiste la atelectasia segmentaria del lóbulo inferior izquierdo. No se observa nódulos sospechosos. Superficies pleurales y pericardio sin alteraciones. Moderado derrame de pleural bilateral, sin variaciones significativas. Corazón de tamaño aumentado, con dilatación de la aurícula derecha. Grandes vasos mediastínicos de trayecto conservado. Tronco de la arteria pulmonar de 32 mm de diámetro. Ateromatosis aortocoronaria coronaria y de troncos supraaórticos. No se observa linfonodos mediastínicos aumentados de tamaño. Esqueleto torácico sin lesiones destructivas ni infiltrativas evidentes. Se han instalado un catéter venoso central derecho con extremo distal en vena cava superior y una sonda enteral avanzada al estómago, sin acodaduras.
IMPRESIÓN: Resolución de los focos de condensación del lóbulo superior derecho y lóbulo medio y disminución de tamaño de los focos del lóbulo inferior derecho. Aumento de los signos congestivos pulmonares. Derrame pleural bilateral, sin cambios. Cardiomegalia. Dilatación del tronco de la arteria pulmonar. Ateromatosis aortocoronaria y de troncos supraaórticos.